Informe de TC de tórax

Hallazgos:
Artefacto de movimiento que limita parcialmente el estudio. Vía aérea central permeable. Persiste engrosamiento del intersticio peribronquial. No se observa focos de condensación ni nódulos sospechosos. Se mantiene el engrosamiento septal liso, mayor en bases. Enfisema paraseptal leve y centroacinar confluente, sin cambios. Tenue vidrio esmerilado en aspecto declive del LID, sin cambios. Derrame pleural moderado de similar cuantía, con atelectasia pasiva parcial del LID. Se ha resuelto el derrame pleural izquierdo. Cardiomegalia global. Dispositivo desfibrilador en región pectoral izquierda con extremo distal del catéter en VD. Calcificaciones coronarias. Pericardio fino. Tronco de la arteria pulmonar mide 34 mm, sin cambios. Resto de los grandes vasos mediastínicos de trayecto y calibre normal. Placas de ateroma cálcicas parietales en aorta y troncos supraaórticos. No se han agregado adenopatías mediastínicas. No se observa lesiones óseas de aspecto agresivo. Signos de daño hepático crónico con moderada ascitis, de similar cuantía. Vesícula en porcelana.

Impresión:
Persisten los signos de congestión pulmonar asociados a moderado derrame pleural derecho, de similar cuantía. Se he resuelto el derrame pleural izquierdo. Moderada ascitis, de similar cuantía. Resto sin cambios.